Tomografía computada de tórax
Descripción de hallazgos: Los pequeños nódulos pulmonares sin variaciones. No han aparecido otros nódulos. No se observan focos de condensación ni signos de enfermedad intersticial. Grandes vasos de configuración y calibre normal. Calcificaciones parietales aorticas. Corazón de tamaño normal. Linfonodos hiliares y mediastínicos sin alteraciones.
Impresión: Control de pequeños nódulos pulmonares, sin variaciones al comparar con estudio previo.